TC DE TÓRAX

HALLAZGOS:
Se logra adecuado contraste a nivel de arteria pulmonar y ramas segmentarias. Se observan defectos de llene sugerentes de trombos en el pulmón derecho, en la rama del segmento anterior del lóbulo superior derecho y la rama basal anterior del lóbulo inferior. Arteria pulmonar a nivel de la bifurcación de calibre normal. Cámaras cardiacas de tamaño normal, sin desviación de septo. Pulmones bien insuflados, se visualiza opacidad en cuña en el segmento basal anterior de lóbulo inferior derecho, de densidad con densidad heterogénea, con predominante vidrio esmerilado, sugerente de infarto pulmonar. Leve derrame pleural derecho, asociado a pequeña atelectasia pasiva adyacente. Árbol tráqueo-bronquial principal permeable. Grandes vasos mediastínicos de trayecto y calibre normal. No se observa linfonodos mediastínicos aumentados de tamaño.

IMPRESIÓN:
Signos de tromboembolismo pulmonar segmentario asociado a signos de infarto pulmonar del segmento basal anterior. Pequeño derrame pleural laminar derecho.